Descripción de hallazgos: Árbol tráqueo-bronquial principal permeable. No se identifica focos de condensación. Pequeño nódulo calcificado benigno en el segmento basal lateral del lóbulo inferior derecho y pequeño nódulo de 2 mm en el segmento medial del lóbulo medio, sin cambios. No se observa derrame pleural. Pericardio sin alteraciones. Corazón de tamaño normal. Ateromatosis cálcica de arterias coronarias. No se observan linfonodos mediastínicos aumentados de tamaño. Grandes vasos mediastínicos de trayecto y calibre normales. Placas de ateroma del arco aórtico y troncos supraaórticos. Esqueleto torácico sin lesiones traumáticas ni infiltrativas evidentes. Alambres de esternotomía continuos.
Impresión: Estudio sin evidencias de diseminación secundaria y sin cambios significativos.